Hallazgos:
Árbol tráqueo-bronquial principal permeable. Nódulo sólido de 2 mm en segmento anterior lóbulo superior derecho. Opacidades lineales retractiles en ambos lóbulos inferiores de aspecto cicatrizal, pequeños focos de condensación periféricos en LII. No se observa derrame pleural. Corazón de tamaño normal. Grandes vasos mediastínicos de trayecto y calibre normal. Tronco de la arteria pulmonar mide 28 mm, Aorta ascendente de 35 mm y aorta descendente de 27mm. No se observa linfonodos mediastínicos aumentados de tamaño. Sin lesiones óseas destructivas.

Impresión:
Nódulo pulmonar lóbulo superior izquierdo de naturaleza indeterminada. Cicatrices parenquimatosas en ambos lóbulos inferiores, pequeños focos de condensación en LII.